TC DE TÓRAX
HALLAZGOS: Examen técnicamente adecuado, con buena opacificación de la arteria pulmonar y sus ramas. Se observan múltiples defectos de llene compatibles con trombos en la arteria para el lóbulo inferior izquierdo y de ramas para los segmentos basal posterior, basal lateral y superior del lóbulo inferior derecho, además de una rama subsegmentaria apicoposterior izquierda. No se observan signos de sobrecarga ventricular. El tronco de la arteria pulmonar mide 25 mm de diámetro. Cámaras cardiacas de tamaño conservado, con relación VD/VI < 1, no se observa desviación del septo interventricular a izquierda. Grandes vasos mediastínicos sin alteraciones. No se observan linfonodos mediastínicos aumentados de tamaño. Superficies pleurales y pericardio sin alteraciones. Árbol traqueo-bronquial principal permeable. Pulmones moderadamente insuflados, con foco de condensación irregular de forma triangular, de vértice pleural, que compromete gran parte de los segmentos basal posterior y lateral del LII, sugerente de infarto. Pequeñas atelectasias subsegmentarias basales derechas y opacidades lineales subpleurales, probablemente por hipoinsuflación. Esqueleto torácico sin lesiones.
IMPRESIÓN: Tromboembolismo pulmonar segmentario y subsegentario bilateral, asociado a signos de infarto pulmonar en segmentos basal posterior y lateral izquierdos.